TC de tórax
Hallazgos: Tráquea y bronquios principales permeables. Estructuras vasculares mediastínicas de trayecto y calibre normales. Calcificaciones parietales aórticas. Corazón de tamaño normal. Calcificaciones en arterias coronarias. Pericardio fino. Nódulos pulmonares calcificados a derecha. Finas bandas atelectásicas en las bases pulmonares. Discreto aumento de grosor de las paredes bronquiales y algunas bronquiectasias cilíndricas aisladas. No se observa masa en mediastino que explique compresión extrínseca esofágica.
Impresión: Ateromatosis aórtica y coronaria. Patología de la vía aérea caracterizada por aumento grosor parietal y bronquiectasias cilíndricas. Nódulos pulmonares calcificados de aspecto benigno. Sin evidencia de masa en mediastino posterior.